TOMOGRAFÍA COMPUTADA DE TÓRAX

HALLAZGOS:
Cánula subclavia derecha permeable, a nivel de su sitio de inserción hay una voluminosa colección que contiene material hemático, y algunas burbujas de gas, mide 11 x 6,5 cm y presenta signos de sangrado activo a nivel del sitio de inserción. Infiltración de material hemático de la pared torácica y abdominal derechas. Cánula cava inferior se observa permeable. Árbol traqueo bronquial principal permeable. Impactación mucosa en bronquios basales de ambos lóbulos inferiores. Valoración de parénquima pulmonar limitada por artefacto de movimiento en estas condiciones no identifico alteraciones del parénquima pulmonar aireado, hay extensa atelectasia pasiva de ambos lóbulos inferiores. Derrame pleural bilateral de moderada cuantía, con atenuación en rango de agua. Aorta torácica de calibre normal, balón de contra pulsación en aorta descendente, su extremo más caudal se encuentra en relación a la arteria mesentérica superior. No observo neumotórax. Arteria pulmonar permeable en su región central, catéter pulmonar con extremo distal en rama principal derecha. Corazón de tamaño normal, stent en arteria coronaria derecha. Leve derrame pericárdico.

IMPRESIÓN DIAGNÓSTICA:
Extenso hematoma de pared torácica y abdominal derecha, signos de sangrado a nivel de inserción de cánula subclavia. Derrame pleural bilateral moderado con atelectasia secundaria de lóbulos inferiores. Balón de contra pulsación aórtico en posición caudal, en relación a ramas abdominales.